TC de tórax

Descripción de hallazgos:
Árbol traqueo-bronquial principal permeable. No se observan imágenes de condensación. Persisten sin variaciones significativas dos pequeños nódulos pulmonares de 2 mm, uno en el lóbulo superior derecho (imagen 130) y otro en lóbulo inferior izquierdo (imagen 176) . En particular, no han aparecido nódulos sospechosos. No se identifica derrame pleural. Cámaras cardiacas de tamaño conservado. Pericardio sin alteraciones. Grandes vasos mediastínicos de trayecto y calibre normales. No se observa linfonodos mediastínicos aumentados de tamaño. Esqueleto torácico sin lesiones traumáticas ni infiltrativas evidentes.

Impresión:
Pequeños nódulos pulmonares bilaterales, sin cambios respecto a estudio previo.